DESCRIPCIÓN DE HALLAZGOS:
Se logra adecuado contraste a nivel de arteria pulmonar y ramas segmentarias. No se observan defectos de llene sugerentes de trombos. Arteria pulmonar a nivel de la bifurcación de calibre límite superior, mide 30 mm. No se observa desviación de septo y relación VD/VI menor a 1. Corazón de tamaño normal. Aorta torácica de calibre normal, permeable, con calcificaciones parietales en el arco aórtico. Árbol tráqueo-bronquial principal permeable. Pulmones bien insuflados, sin imágenes de condensación. Algunas imágenes parcheadas de atenuación en vidrio esmerilado con patrón en mosaico, asociado a leve engrosamiento bronquial y reticulado periférico. No se observa derrame pleural. Linfonodos paratraqueales inferiores derechos, aumentado de tamaño hasta 16 mm Quistes hepáticos de aspecto simple en segmento IVA. Hernia hiatal con ascenso del fondo gástrico.

IMPRESIÓN:
Examen sin evidencias de tromboembolismo pulmonar. Leve aumento de calibre del tronco de la arteria pulmonar. Vidrio esmerilado con patrón en mosaico que puede ser secundario a cambios obstructivos de la vía aérea o enfermedad intersticial. Ateromatosis aórtica. Quistes hepáticos de aspecto simple Hernia hiatal